INFORME DE TC DE TÓRAX

HALLAZGOS:
Tráquea y bronquios principales permeables. Opacidades en vidrio esmerilado de aspecto hipoinsuflatorio y bandas atelectásicas que en su mayoría se resuelven en adquisición en prono. No se observan focos de condensación ni nódulos pulmonares sospechosos. Enfisema centrolobulillar y paraseptal leve, estable. No se observa derrame pleural ni pericárdico. Corazón de tamaño normal. Stent en descendente anterior. Grandes vasos mediastínicos permeables y de calibre conservado. Ateromatosis de arterias coronarias, aorta y vasos supraaórticos. Pequeña placa ateromatosa ulcerada en tercio proximal de la subclavia izquierda. Reservorio de quimioterapia pectoral derecho con extremo distal del catéter en atrio derecho. No se observan linfonodos mediastínicos, hiliares ni axilares aumentados de tamaño. No se observan lesiones óseas traumáticas ni infiltrativas.

IMPRESIÓN:
Examen sin evidencia de diseminación torácica de primario conocido. Enfisema pulmonar estable. Ateromatosis aórtica, coronaria y de vasos supraaórticos. Resto del estudio sin nuevos hallazgos